Hallazgos:
Semiluna hiperdensa en aorta ascendente, compatible con hematoma intramural, que compromete desde la unión sinotubular hacia distal, el arco aórtico y aorta descendente, no presenta signos de sangrado activo ni evidencia de ulceraciones en la superficie vascular. El hematoma presenta un espesor máximo de 11 mm. La aorta ascendente tiene un diámetro máximo de 42 mm, el arco aórtico de 38 mm y la aorta descendente de 38 mm. No se observa flap de disección. Los troncos supraaórticos se encuentran permeables, sin hematoma, al igual que el origen de las arterias coronarias. Tronco de la arteria pulmonar de 26 mm de diámetro. Corazón de tamaño normal. No se observa derrame pleural ni pericárdico. Linfonodos mediastínicos de tamaño normal. Árbol traqueo-bronquial principal permeable. No se observa nódulos sospechosos. Atelectasias parciales en ambos lóbulos inferiores. Esqueleto torácico sin lesiones. Disminución difusa de la densidad hepática, compatible con esteatosis.

Impresión:
Hematoma intramural aórtico Stanford A con extensión a aorta descendente.